Informe de TC de tórax
Descripción de hallazgos: Traqueo-bronquial principales permeables. Leve engrosamiento bronquial difuso. No se observan imágenes de condensación. Vidrio esmerilado predominante subpleural en lóbulos superiores y peribronquial en lóbulos inferiores. escasas opacidades centrolobulillares en lóbulos superiores. No se observan nódulos pulmonares sospechosos. Leve a moderado de enfisema centrolobulillar y paraseptal de predominio en lóbulos superiores. Corazón de tamaño normal. Ateromatosis en vasos coronarios. Pericardio sin alteraciones. No se observa derrame pleural. Grandes vasos mediastínicos de calibre y trayecto normales. Escasas calcificaciones en arco aórtico. No se observan adenopatías mediastínicas. Linfonodos calcificados hiliares derechos. Esqueleto torácico sin lesiones de aspecto infiltrativo ni destructivo evidentes. Aumento del tamaño de la glándula tiroides.
Impresión: Signos de bronquiolitis respiratoria, enfisema pulmonar, y discreta alteración intersticial sin caracteres de especificidad, entidades vinculadas al hábito tabáquico. Ateromatosis aorto coronaria. Bocio.